TC de tórax
Descripción de hallazgos: Árbol traqueobronquial principal permeable. Opacidades en vidrio esmerilado de distribución periférica y hacia las bases en forma bilateral, con foco de condensación en el segmento basal posterior del lóbulo inferior izquierdo. No se observan nódulos pulmonares sospechosos. Trazas de enfisema centroacinar en lóbulo superior derecho. Superficies pleurales y pericárdica sin alteraciones. No observa derrame pleural. Corazón de tamaño normal. Grandes vasos mediastínicos de trayecto y calibre normal. Leve ateromatosis aórtica cálcica. No se observa linfonodos mediastínicos aumentados de tamaño. Esqueleto torácico sin lesiones de aspecto agresivo. En las porciones visibles del abdomen se identifica contenido denso vesicular, compatible con barro biliar.
Impresión: Los hallazgos descritos son altamente sugerentes de neumopatía por COVID-19. Trazas de enfisema centroacinar en el LSD. Leve ateromatosis aórtica. Barro biliar vesicular.